Informe de TC de tórax

Descripción de hallazgos:
Árbol traqueobronquial permeable. Corazón de tamaño normal. Aorta de trayecto y calibre habitual. No se observan linfonodos mediastínicos aumentados de tamaño. Fracturas desde la 2° hasta la 4° costilla derecha en su aspecto anterior, no desplazada.

Impresión:
Fracturas costales derechas.